Informe de TC de tórax
Hallazgos: Árbol traqueobronquial principal permeable. Engrosamiento bronquial difuso leve. Leve enfisema pulmonar centrolobulillar de predominio lóbulos superiores. No se observan focos de condensación. Algunos pequeños nódulos pulmonares calcificados. La opacidad en vidrio esmerilado descrita en estudio previo en control actual se define mejor e impresiona corresponder a imagen de engrosamiento bronquial distal y cruce de vasos. No se identifican linfonodos mediastínicos ni axilares aumentados de tamaño. No se identifica derrame pleural ni pericárdico. Corazón de tamaño normal. Placas calcificadas en vasos coronarios. Grandes vasos mediastínicos de calibre y trayecto habituales. Placas ateromatosas aórticas hipodensas parcialmente calcificadas. También se identifican placas en origen del tronco arterial braquiocefálico y de la carótida interna izquierda. Cambios degenerativos multisegmentarios en columna. No se identifican lesiones de aspecto infiltrativo.
Impresión: Examen sin evidencias de diseminación intratorácica. Enfisema pulmonar leve. Ateromatosis calcificada aortocoronaria y de vasos supraaórticos.